Hallazgos:
Árbol traqueo-bronquial principal permeable. No se observan focos de condensación ni nódulos sospechosos. Nódulo con atenuación en vidrio esmerilado del segmento posterior del lóbulo inferior izquierdo de 6 mm (imagen 218). Superficies pleurales normales, sin derrame. Corazón de tamaño normal. Aorta torácica y arteria pulmonar de calibre conservado. No se observan linfonodos mediastínicos aumentados de tamaño. Esqueleto torácico sin lesiones traumáticas ni infiltrativas evidentes. Reservorio de quimioterapia subcutáneo en región pectoral derecha y catéter con extremo distal en vena cava superior.

Impresión:
Aparición de una pequeña opacidad nodular en vidrio esmerilado en la base izquierda, posiblemente inflamatoria. Se sugiere controlar.